TC DE TÓRAX
DESCRIPCIÓN DE HALLAZGOS: Árbol traqueo-bronquial principal permeable. Pulmones adecuadamente insuflados, sin imágenes de condensación ni nódulos mayores de 6 mm. Opacidad en vidrio esmerilado con algunas atelectasias subsegmentarias en el lóbulo inferior derecho. Leve derrame pleural derecho. Superficies pericardio sin alteraciones. Corazón de tamaño normal. En el mediastino anterior se identifica masa multilobulada, de bordes bien definidos, que mide 79 x 79 x 90 mm en sus diámetros transverso, anteroposterior y longitudinal respectivamente, con moderado realce con el uso de contraste, en su interior se identifica área hipodensa, con densidad líquida que mide 33 x 20 x 15 mm. La masa mencionada contacta y comprime el origen de la vena cava superior, la cual recupera su calibre hacia cefálico. Los restantes vasos mediastínicos de trayecto y calibre normal. Múltiples linfonodos aumentados de tamaño prevasculares y paraaórticos de hasta 23 mm. Esqueleto torácico sin lesiones.
IMPRESIÓN: Masa de aspecto neoplásico, del mediastino anterior, que contacta y comprime la vena cava superior, con múltiples adenopatías prevasculares y paraaórticas asociadas, con discreto realce, considerar dentro de los diagnósticos diferenciales un linfoma o una neoplasia de células germinales. Opacidades en vidrio esmerilado con algunas atelectasias subsegmentarias en el lóbulo inferior derecho, inespecíficas. Mínimo derrame pleural derecho.